TC de tórax

Hallazgos:
Vía aérea principal permeable. No se observa foco de condensación. Nódulo de 3 mm en el segmento lingular superior (imagen 88). Superficies pleurales lisas. No hay derrame pleural. Corazón de tamaño normal. Grandes vasos del mediastino de calibre normal, permeables. No se identifican adenopatías mediastínicas. Esqueleto torácico sin alteraciones significativas.

Impresión:
Pequeño nódulo pulmonar de naturaleza indeterminada.